Hallazgos:
Tráquea de calibre normal. Se observa un tapón mucoso a nivel del bronquio intermedio que se extiende por el bronquio para los segmentos basales derechos. Bronquio principal izquierdo de calibre conservado y permeable. Cavidades cardíacas de tamaño normal. Aorta de calibre conservado y permeable. Vasos supraaórticos de calibre conservado y permeables. No se observa derrame pericárdico. Parénquima pulmonar con atelectasia del lóbulo inferior derecho. Atelectasia pasiva de los segmentos basales izquierdos. No se observa masas de focos de condensación. No se observa derrame pleural ni neumotórax. Elementos de fijación en la columna dorso-lumbar con tornillos transpediculares.

Impresión:
Tapón mucoso en bronquio intermedio derecho, con atelectasia de los segmentos basales derechos. Atelectasia pasiva de los segmentos basales izquierdos.